INFORME DE TC DE TÓRAX
HALLAZGOS: Se obtiene contraste adecuado de la arteria pulmonar. Tronco de la arteria pulmonar de calibre normal. Árbol tráqueo-bronquial principal permeable. No se observa defectos de llene sugerentes de trombo. No se observa dilatación de arterias bronquiales. Camaras cardíacas de tamaño normal. Aorta de calibre normal. Tronco arterial braquiocefalico derecho tortuoso. Insuflación pulmonar adecuada. No se observa focos de condensación. No se observa derrame pleural. No se observa linfonodos mediastínicos aumentados de tamaño. Corazón de tamaño normal.
IMPRESIÓN: Examen negativo para tromboembolismo pulmonar.